Informe de TC de tórax

Hallazgos:
Vía aérea central permeable. No se observan focos de condensación ni nódulos sospechosos. Finas bandas atelectásicas bibasales. Nódulos calcificados bilaterales menores de 3 mm y nódulo calcificado subpleural basal posterior derecho de 6 mm, benignos. Nódulo poligonal sólido adyacente a la cisura menor derecha de 4 mm, con características de linfonodo intrapulmonar. Superficies pleurales sin alteraciones. Corazón de tamaño normal. Pericardio fino. Grandes vasos mediastínicos de trayecto y calibre conservados. No se observan adenopatías mediastínicas. Algunos linfonodos mediastínicos parcialmente calcificados. Nódulo tiroideo izquierdo de 14 mm. Calcificaciones mamarias bilaterales. No se observa lesiones óseas de aspecto agresivo. Cambios degenerativos multisegmentarios cervicodorsales.

Impresión:
Nódulos pulmonares bilaterales de aspecto benigno. Nódulo tiroideo izquierdo.